Descripción de hallazgos:
Arbol traqueo bronquial principal permeable .Se observa engrosamiento de pared bronquiales en el lóbulo inferior derecho Los segmentos de lóbulo medio se observan disminuidos de volumen, ascenso de cisura menor, atelectasias y bronquiectasias No se observan focos de condensación ni nódulos pulmonares. Superficie pleural y pericárdicas sin alteraciones. Derrame pleural bilateral mayor a derecha este ultimo asociado atelectasias y condensación Leve derrame pericardico.Tamaño cardíaco normal. Grandes vasos mediastínicos de trayecto y calibre conservado, con calcificaciones parietales aórticas y coronarias No se observan linfonodos mediastínicos aumentados de tamaño. Esqueleto torácico sin lesiones destructivas ni expansivas. Espondilosis multisegmentaria. Artefacto de movimiento que altera el alineamiento del cuerpo esternal Sonda enteral con extremo ubicado en intestino Calcificaciones de suprarrenales

Impresión:
Derrame pleural bilateral mayor a derecha asociado atelectasia y condensación, no pudiendo descartar foco infeccioso subyacente Atelectasia y bronquiectasias en lóbulo medio derecho. Leve derrame pericárdico. Ateromatosis cálcica aórtica y coronaria.